TC de tórax
Hallazgos: Árbol traqueo-bronquial principal permeable. Opacidade en vidrio esmerilado y centrolobulillares en los segmentos anteriores y apicales de los lóbulos superiores. No se observa focos de condensación ni nódulos mayores de 4 mm.. Enfisema centrolobulillar y paraseptal en ambos lóbulos superiores. Quiste de 10 mm de pared fina en el segmento basal lateral del LII, de aspecto enfisematoso. Superficies pleurales y pericardio sin alteraciones. Corazón de tamaño normal. Grandes vasos mediastínicos de trayecto y calibre normales. Leve ateromatosis aórtica y de arterias coronarias. No se observan linfonodos mediastínicos mayores de 10 mm.. Fracturas de aspecto antiguo del sexto y séptimo arcos costales posteriores derechos. Esteatosis hepática.
Impresión: Las opacidades en vidrio esmerilado descritas en los lóbulos superiores son de probable origen inflamatorio. Enfisema pulmonar. Leve ateromatosis aórtica y coronaria.